INFORME DE TC DE TÓRAX
DESCRIPCIÓN DE HALLAZGOS: Árbol tráqueo-bronquial principal permeable. Mínima dilatación bronquial basal derecha. Pulmones sin imágenes de condensación. No se observa nódulos pulmonares sospechosos. Persiste pequeño nódulo de 2 mm paracisural derecho (imagen 81) de aspecto no agresivo, sin cambios. Grandes vasos mediastínicos de trayecto y calibre normal. No se observa derrame pleural ni derrame pericárdico. No se observa linfonodos mediastínicos aumentados de tamaño. Corazón de tamaño normal. Pequeños nódulos tiroideos hipodensos bilaterales, el mayor de ellos mide 5 mm a izquierda. Esqueleto torácico sin lesiones infiltrativas. Secuela de fractura clavicular derecha. Hernia diafragmática posterior derecha con contenido adiposo, sin cambios.
IMPRESIÓN: Sin evidencias de diseminación secundaria